Descripción de hallazgos:
Vía aérea principal permeable. No se observa focos de condensación. Nódulo pulmonar sólido de 6 mm en el segmento superior del lóbulo inferior izquierdo, adyacente a la cisura mayor, puede corresponder a linfonodo intrapulmonar y que ha variado. No se observa otros nódulos. Tampoco derrame pleural. Grandes vasos mediastínicos de calibre normal. Calcificaciones parietales aórticas. Corazón de tamaño normal. No se observa derrame pericárdico. Calcificaciones coronarias. No se identifican adenopatías. Sin lesiones óseas de carácter agresivo. Colaterales venosas mediastínicas paracardíacas derechas.

Impresión diagnóstica:
Sin evidencia de diseminación torácica. Ateromatosis aortocoronaria.